Informe de TC de tórax
Descripción de hallazgos: Árbol traqueo-bronquial principal permeable. Pulmón derecho trasplantado presenta hiperinsuflación, con algunas bandas atelectásicas basales y del lóbulo medio. . Extensa fibrosis del pulmón izquierdo, manifestada principalmente por panalización. No se identifica focos de condensación ni nódulos sospechosos. No se identifica derrame pleural ni pericárdico. Corazón aumentado de tamaño, con dilatación de la aurícula izquierda, desplazado hacia la izquierda. Dilatación del tronco de la arteria pulmonar hasta 31 mm. Extenso trombo calcificado del nacimiento de la arteria pulmonar izquierda ya visto estudio previo. El resto de los vasos mediastínicos de trayecto y calibre normales, con algunas placas ateromatosas aórticas y de troncos supraaórticos. No se identifican adenopatías hiliares ni mediastínicas. Fractura por aplastamiento de los cuerpos vertebrales de T5, T7, T11, T12 y L1, la de T11 no estaba presente en estudio anterior. Fractura antigua del arco anterior del de la tercera a la quinta costilla derecha, conocidas, con fusión parcial de arcos. Fractura del manubrio cuerpo esternal consolidadas.
Impresión diagnóstica: Cambios post trasplante pulmonar derecho. Severa enfermedad intersticial fibrosante en el pulmón izquierdo. Dilatación de arteria pulmonar. Ateromatosis aórtica. Cardiomegalia. Fractura por aplastamiento de cuerpos vertebrales dorsales y lumbares, la de T11 no presente en examen previo.